Informe de TC de tórax
Hallazgos: Aorta y arteria pulmonar permeables de calibre normal. No se observan defectos de llenado sugerentes de tromboembolismo pulmonar. Corazón de tamaño normal. No se observa derrame pericardico. No se observan adenopatías mediastínicas. Tubo de traqueostomía con extremo distal a 2,7cm de la carina aproximadamente. Bronquios principales permeable. Pulmones poco insuflados. Atelectasias casi completa del lóbulo inferior izquierdo y de segmentos basales del lóbulo inferior derecho. Leve derrame pleural izquierdo. No se observa neumotórax.
Impresión: Examen sin signos de tromboembolismo pulmonar. Atelectasias segmentarias de ambos lóbulos inferiores. Leve derrame pleural izquierdo.